TOMOGRAFÍA COMPUTADA DE TÓRAX
HALLAZGOS: Tráquea y vía aérea principal permeable. Pulmones bien insuflados, sin imágenes sugerentes de condensación. En el lóbulo medio se identifican dos nódulos, uno de base subpleural que mide 4 mm de diámetro mayor y el otro redondeado, de 3 mm. No se identifica derrame pleural ni neumotórax. Grandes vasos mediastínicos de configuración habitual. El calibre de la arteria pulmonar es normal, mide 2,5 cm. Corazón de tamaño normal. No se identifica linfonodos mediastínicos aumentados de tamaño. Linfonodos axilares izquierdas aumentados de tamaño de hasta 17 mm. Aorta torácica de calibre conservado, y configuración habitual.
IMPRESIÓN: Nódulos pulmonares derecho, de naturaleza indeterminada. Adenopatías axilares izquierdas